Tomografía computada de tórax

Hallazgos:
Arbol tráqueo bronquial principal permeable. Masa pulmonar de 6.9 cm. de diámetro, ubicada en el segmento basal lateral del lóbulo inferior derecho, con amplio contacto con la pleura. Nódulo de 17 mm. en segmento basal anterior y de 22.9 cm. en segmento basal medial de este mismo lóbulo. Tres nódulos de aproximadamente 10 mm cada uno en el segmento lingular inferior. Por lo menos 3 nódulos inferiores a 5 mm. en segmentos basales del lóbulo inferior izquierdo. No observo derrame pleural. Múltiples placas pleurales calcificadas a derecha. No observo adenopatías. Engrosamiento de las paredes del esófago en su tercio proximal. La glándula suprarrenal derecha presenta nodulo de 2.6 cm

Impresión diagnóstica:
Los hallazgos son compatibles con una neoplasia broncogenica de lóbulo inferior derecho asociado a múltiples nódulos pulmonares bilaterales, y a un nódulo en la glándula suprarrenal derecha.